TC de tórax
Hallazgos: Fracturas costales anteriores, en el 6° y 7° arcos costales derecho y en el 6° arco costal izquierdo, no desplazadas. Fractura desplazada del 5° arco costal izquierdo, con sobreposición de 10 mm entre los fragmentos. Las izquierdas, se asocian a aumento de volumen y densidad de los músculos intercostales y partes blandas vecinas. Árbol traqueo-bronquial principal permeable. Atelectasias pasivas de los segmentos posteriores de ambos lóbulos superiores e inferiores. No se observan imágenes de condensación ni nódulos sospechosos. No se observa derrame pleural ni neumotórax. Corazón de tamaño normal. Pericardio sin alteraciones Grandes vasos mediastínicos de trayecto y calibre normales. No se observan linfonodos mediastínicos aumentados de tamaño.
Impresión diagnóstica: Fracturas costales bilaterales.